TC de tórax

Hallazgos:
Vía aérea principal permeable, pequeño traqueocele posterolateral derecho. No se observa focos de condensación ni nódulos pulmonares de morfología sospechosa. Pequeñas opacidades subpleurales posteriores en el lóbulo inferior izquierdo, de aspecto hipoventilatorio. No se observa derrame pleural. Grandes vasos mediastínicos permeables y de calibre normal. Corazón de tamaño normal, no se observa derrame pericárdico. No se identificaron adenopatías. Sin lesiones óseas de carácter agresivo.

Impresión diagnóstica:
Sin hallazgos patológicos.